Hallazgos: Vía aérea principal permeable. No se observa focos de condensación ni nódulos pulmonares mayores de 4 mm. Escaso enfisema paraseptal en lóbulo superior derecho. Material de sutura en la región apical del pulmón derecho. No se observa derrame pleural. Corazón de tamaño normal. Pericardio sin alteraciones. Grandes vasos del mediastino permeables y de calibre conservado. Linfonodos mediastínicos e hiliares de tamaño normal. Esqueleto torácico sin lesiones destructivas.
Impresión: Examen sin evidencias de diseminación intratorácica de su primario conocido.